Tomografía computada de tórax

Hallazgos:
Árbol tráqueo-bronquial principal permeable. No se observa imágenes de condensación ni nódulos mayores a 4 mm. Nódulo calcificado en el lóbulo superior izquierdo, benigno. No se observa derrame pleural. Corazón de tamaño conservado. Pericardio sin alteraciones. Grandes vasos mediastínicos de trayecto y calibre conservado. No se observa linfonodos mediastínicos aumentados de tamaño. Esqueleto óseo torácico sin evidencias de lesión ósea traumática ni destructiva.

Impresión:
Examen sin hallazgos patológicos.